Tomografía computada de tórax
Hallazgos: Árbol tráqueo-bronquial principal permeable. Opacidades parenquimatosas subpleurales retráctiles en los segmentos apical y posterior del lóbulo superior derecho y superior del lóbulo inferior ipsilateral, asociadas a bronquiectasias, de aspecto ciatricial. Enfisema paraseptal sustancial y centrilobulillar leve. Superficies pleurales y pericardio sin alteraciones. No se observa derrame pleural. Corazón de tamaño normal. Calcificaciones de vasos coronarios. Tronco de la arteria pulmonar de calibre normal. Leve dilatación de las arterias pulmonares derecha e izquierda. El resto de los grandes vasos mediastínicos presentan trayecto y calibre normales. Ateromas parcialmente calcificados de aorta y vasos supraaórticos, con trombos murales en la aorta descendente, el mayor alcanza los 7 mm de espesor. Numerosas adenopatías necróticas de localización cervical posterior izquierda, supraclavicular izquierda, paratraqueal superior e inferior bilateral, hiliar derecha, subcarinal, subaórtica, paraaórtica, periaórtica y en la cadena mamaria izquierda, de hasta 19 mm de eje menor. No se identifican lesiones de carácter agresivo en el esqueleto torácico. Espondilosis dorsal.
Impresión diagnóstica: Numerosas adenopatias necróticas mediastínicas e hiliares, por probable diseminación ganglionar tumoral. Opacidades retráctiles en el lóbulo superior e inferior derechos, asociados a bronquiectasia, cicatriciales. Ateromatosis calcificada aortocoronaria y de vasos supraaórticos. Ateromatosis aórtica compleja. Enfisema pulmonar severo. Espondilosis dorsal.